TC de tórax

Antecedentes clínicos:
Control nódulos pulmonares. Se cuenta con el informe de tomografía de noviembre de 2015.

Descripción de hallazgos:
Tráquea y bronquios permeables. Persiste una pequeña opacidad nodular en relación a la cisura menor de 5 mm. Persiste también un nódulo de 2 mm en el lóbulo inferior izquierdo (imagen 85). No se observan focos de condensación ni derrame pleural. Pequeña calcificación pleural derecha. Aorta torácica y tronco de la arteria pulmonar de calibre conservado. Aterosclerosis aórtica. Corazón de tamaño normal. No se observan adenopatías mediastínicas o hiliares. Tiroides de estructura heterogénea. No se observan lesiones óseas. Glándulas suprarrenales prominentes, a derecha con una gruesa calcificación.

Impresión:
Pequeñas imágenes nodulares sin cambios según informe de tomografía previa